Descripción de hallazgos: Árbol traqueo-bronquial principal permeable. No se observan imágenes de condensación ni nódulos sospechosos. Superficies pleurales y pericardio sin alteraciones. Corazón de tamaño normal Grandes vasos mediastinicos de trayecto y calibre normales. No se observa linfonodos mediastinicos aumentados de tamaño. Esqueleto torácico sin lesiones traumáticas ni infiltrativas evidentes. Nódulos tiroideos hipodensos bilaterales de hasta 10 mm.
Impresión: Examen sin evidencias de diseminación torácica de primario conocido. Nódulos tiroideos bilaterales.